Tomografía computada de tórax
Hallazgos: Árbol traqueo-bronquial principal permeable. Pulmones adecuadamente insuflados, sin imágenes de condensación. Nódulo de 2 mm en segmento superior del LSD, posiblemente impactación mucosa bronquial. Superficies pleurales sin alteraciones. Corazón de tamaño normal, crecimiento de aurícula derecha. Pericardio sin alteraciones. Grandes vasos mediastínicos de trayecto y calibre normales. No se observan linfonodos mediastínicos aumentados de tamaño. Esqueleto torácico sin lesiones.
Impresión: Dilatación de AD, se sugiere complementar con ecocardiografia.